Informe de TC de tórax
Hallazgos: Vía aérea principal permeable. No se observan focos de condensación. Pequeños nódulos pulmonares derechos de hasta 4 mm. No se observa derrame pleural ni neumotórax. Grandes vasos mediastínicos de tamaño normal. Corazón de tamaño normal. Linfonodos mediastínicos de tamaño normal. Cambios post quirúrgicos en esófago distal, con signos de esófago-entero anastomosis.
Impresión diagnóstica: Pequeños nódulos pulmonares derechos de naturaleza indeterminada.